Hallazgos:
Tráquea y bronquios principales permeables. Pequeños nódulos calcificados en el segmento ápico posterior del lóbulo superior izquierdo no mayores de 2.5 mm., sin variaciones con respecto a examen previo Cámaras cardíacas de tamaño normal. No se observa derrame pericárdico. Grandes vasos mediastínicos de configuración habitual No se observan linfonodos mediastínicos aumentados de tamaño.

Impresión:
Examen sin hallazgos de significado patológico.